INFORME DE TC DE TÓRAX

HALLAZGOS:
Examen técnicamente adecuado, con buena opacificación de la arteria pulmonar y sus ramas. No se observan defectos de llene en el árbol arterial pulmonar compatibles con trombos. Persiste la dilatación del tronco de la arteria pulmonar, mide actualmente 36 mm de diámetro. Cardiomegalia a expensas de las cavidades derechas, con relación VD/VI > 1. Restantes grandes vasos mediastínicos sin alteraciones. Catéter venoso central izquierdo con extremo distal insinuado en la vena cava superior. No se observan linfonodos mediastínicos aumentados de tamaño. Moderado derrame pleural izquierdo. Catéter tipo pigtail intercostal derecho con extremo distal en la cavidad pleural. Árbol traqueo-bronquial principal con impactaciones en bronquios para los lóbulos inferiores. Tubo traqueal con extremo distal de 25 mm de la carina. Ha aumentado el derrame pleural izquierdo actualmente de moderada cuantía, que determina atelectasia completa del lóbulo inferior izquierdo. Mínimo derrame pleural derecho, con un catéter tipo pigtail intercostal ipsilateral bien situado y atelectasia parcial del lóbulo inferior derecho. Ha aumentado el engrosamiento de las septos interlobulillares de predominio en lóbulos superiores, y han aparecido opacidades en vidrio esmerilado bilaterales. Menor cantidad de líquido pericárdico. Resto sin cambios significativos que consignar.

IMPRESIÓN:
Examen sin evidencias de tromboembolismo pulmonar. Derrame pleural bilateral, a izquierda de mayor cuantía y a derecha en menor cantidad. Aumento de la congestión pulmonar con signos de edema pulmonar ha aumentado la atelectasia de ambos lóbulos inferiores y las impactaciones mucosas de los bronquios para ambos lóbulos inferiores. Cardiomegalia y signos de hipertensión pulmonar con sobrecarga del VD. Disminución del derrame pericárdico.